Tomografía computada de tórax
Hallazgos: Árbol tráqueo-bronquial principal permeable. Densidad en vidrio esmerilado difusa y bilateral, con mayor compromiso centrolobulillar, y áreas de tenue infiltrado reticular intralobulillar periférico. Áreas de de atrapamiento aéreo en ambos campos, de predominio en segmento anterior del LSD. Grandes vasos mediastínicos de calibre normal. Tronco de la arteria pulmonar mide 28 mm. Linfonodos mediastínicos levemente aumentados de tamaño, todos menores de 10mm. Corazón de tamaño normal. Leve aumento de tamaño de la tiroides.
Impresión: Enfermedad pulmonar difusa, con patrón no UIP, que presenta características compatibles con neumonia intersticial por hipersensibilidad.